Tomografía computada de tórax

Descripción de hallazgos:
Árbol traqueo-bronquial principal permeable. Pulmones sin imágenes de condensación ni nódulos mayores de 5 mm. Superficies pleurales y pericardio sin alteraciones. Corazón de tamaño normal. Grandes vasos mediastínicos de calibre y trayecto normal. Algunas placas ateromatosas cálcicas en aorta. No se observan linfonodos mediastínicos mayores de 10 mm. Leve espondilosis dorsal. Esqueleto torácico sin lesiones traumáticas ni infiltrativas.

Impresión:
Examen sin hallazgos sugerentes de diseminación torácica. Ateromatosis cálcica de la aorta.